Informe de TC de tórax
Hallazgos: Árbol tráqueo-bronquial principal permeable. Pulmones bien insuflados, sin imágenes de condensación. Nódulos pulmonares pequeños, de 3 mm, ubicados en el segmento anterior del lóbulo superior izquierdo y basal ántero-medial del lóbulo inferior izquierdo y nódulo en cisura mayor derecha, de 3 mm., sin cambios con respecto a examen previo. No se observa derrame pleural. Grandes vasos mediastínicos de trayecto y calibre normal. Corazón de tamaño normal. No se observa linfonodos mediastínicos aumentados de tamaño.
Impresión diagnóstica: Pequeños nódulos pulmonares izquierdos, sin cambios significativos con respecto a examen previo.